TC de tórax
Descripción de hallazgos: Tráquea y bronquios principales permeables. Pulmones sin imágenes de condensación. Algunos nódulos pulmonares bilaterales, los mayores de 5 mm en los lóbulos inferiores. No se observa derrame pleural. Grandes vasos mediastínicos de calibre y trayecto conservados. No se identifican linfonodos mediastínicos ni hiliares aumentados de tamaño. Corazón de tamaño normal. Pericardio sin alteraciones. Imágenes focales nodulares escleróticas en pedículo izquierdo de L1 y cuerpo vertebral T8, inespecíficas.
Impresión: Pequeños nódulos pulmonares bilaterales de naturaleza indeterminada.